Hallazgos: Árbol traqueo-bronquial principal permeable. Pulmones adecuadamente insuflados, sin imágenes de condensación ni nódulos sospechosos. No se identifica derrame pleural ni neumotórax. Corazón de tamaño normal, sin derrame pericárdico. Grandes vasos mediastínicos de trayecto y calibre normales. No se observan linfonodos mediastínicos aumentados de tamaño. No se observa imagen sugerente de hematoma mediastinico. Se identifican lesiones óseas traumáticas. Nefrolitiasis bilateral.
Impresión diagnóstica: Examen sin evidencia lesión traumática. Nefrolitiasis bilateral.